TC DE TÓRAX
HALLAZGOS: Árbol traqueo bronquial principal permeable. Atelectasia parcial basal izquierda y atelectasias subsegmentarias en lóbulos inferiores. Pequeños focos de enfisema subpleural y centrolobulillar pulmonares derechos. Derrame pleural bilateral leve, con componente intracisural a derecha, que se corresponde con imagen nodular visible en Rx previa. Nódulo pulmonar calcificado de 4 mm en segmento superior del lóbulo inferior derecho, benigno. Grandes vasos mediastínicos de calibre normal. Placas de ateroma calcificadas aórticas. Corazón levemente aumentado de tamaño. Linfonodos mediastínicos e hiliares de tamaño normal, algunos de ellos calcificados. Imagen focal hipodensa en riñón izquierdo, posiblemente quiste.
IMPRESIÓN DIAGNÓSTICA: Derrame pleural bilateral leve. Atelectasia parcial basal izquierda. Mínimo enfisema pulmonar. Ateromatosis cálcica aórtica.